HALLAZGOS:
Artefacto de movimiento, limita parcialmente en la evaluación. Árbol traqueobronquial principal permeable. En el lóbulo superior izquierdo se observa una lesión cavitada de 15 mm con una un nódulo intracavitario en situación declive, configurando imagen en luna creciente. Escasas pequeñas opacidades en vidrio esmerilado en lóbulo superior izquierdo de hasta 8 mm. Moderado derrame pleural bilateral, de atenuación líquida, que determina atelectasia prácticamente completa de ambos lóbulos inferiores y algunas subsegmentarias del aspecto posterior de ambos campos pulmonares. Corazón de tamaño normal. Pericardio sin alteraciones. Grandes vasos mediastínicos de calibre y trayecto conservado. No se observan adenopatías mediastínicas. Esqueleto torácico sin lesiones infiltrativas evidentes. Catéter venoso central subclavio derecho con extremo distal en aurícula derecha. Signos tomográficos de anemia, con menor densidad del pool vascular respecto a la pared miocardio. Ascitis.

IMPRESIÓN DIAGNÓSTICA:
Lesión cavitada en lóbulo superior izquierdo con imagen sugerente de colonización fúngica (micetoma). Escasas opacidades en vidrio esmerilado en el lóbulo superior izquierdo, de posible origen inflamatorio infeccioso Derrame pleural bilateral moderado, con atelectasia de ambos lóbulos inferiores. Ascitis.